TOMOGRAFÍA COMPUTADA DE TÓRAX
HALLAZGOS: Subóptima opacificación de la arteria pulmonar y sus ramas principales por condiciones del paciente, en estas condiciones no se aprecian defectos de llenado que sugieran trombos. Cámaras cardiacas de tamaño normal, sin desviación de septo y con relación VD/VI menor a 1. Dilatación del tronco pulmonar, mide 34 mm de diámetro transverso. Restantes grandes vasos mediastínicos de trayecto y calibre normal. Pequeñas placas ateromatosas calcificadas aórticas. Árbol tráqueo-bronquial principal permeable. Atelectasias subsegmentarias bibasales y en los segmentos posterior del lóbulo superior derecho y língular. No se aprecian focos de condensación ni nódulos de aspecto sospechoso. Derrame pleural bilateral de leve cuantía. No se observan adenopatías mediastínicas.
IMPRESIÓN: Examen negativo para tromboembolismo pulmonar. Dilatación del tronco pulmonar. Leve derrame pleural bilateral. Leve ateromatosis aórtica.